Hallazgos:
Árbol traqueo-bronquial principal permeable, con tubo endotraqueal a 40 mm de la carina. Atelectasia de los lóbulos inferiores. Nódulo sólido de 3 mm de diámetro en segmento anterior de lóbulo superior derecho (imagen 93). No se observan nódulos de carácter sospechoso. Derrame pleural bilateral moderado. Corazón de tamaño normal. Grandes vasos mediastínicos de trayecto y calibre conservados. Se observan algunos linfonodos mediastínicos e hiliares derechos calcificados, ninguno mayor a 10 mm. No se identifican lesiones óseas líticas en esqueleto torácico. Secuelas de fracturas costales anteriores a izquierda. Catéter yugular izquierdo con extremo en aurícula derecha y central derecho con extremo distal en vena cava superior. Sonda enteral en hemiabdomen superior.

Impresión:
Atelectasia de lóbulos inferiores. Derrame pleural bilateral.